Informe de TC de tórax

Antecedentes clínicos:
Cuerpo pared bronquial.

Hallazgos:
Tráquea y bronquios principales permeables. En el bronquio para los segmentos basal posterior y basal lateral del lóbulo inferior izquierdo se visualiza un cuerpo extraño con densidad metálica de 11 mm de diámetro, asociado secreciones engrosamiento bronquial, que obstruye el lumen y produce atelectasia en banda segmentaria en el lóbulo inferior izquierdo. Inmediatamente posterior a la salida del bronquio segmentario apical del lóbulo inferior izquierdo se visualiza importante engrosamiento bronquial con estenosis que se encuentra superior al cuerpo extraño. No se observan imágenes de condensaciones ni nódulos pulmonares mayores de 5 mm. Nódulo triangular de 4 mm de forma en la cisura menor, sugerente de linfonodo. Atelectasias basales lineales en lóbulo inferior derecho. Superficies pleurales y pericardio sin alteraciones. Pequeña hernia de Bochdalek de 3 cm con escaso paso de tejido adiposo hacia tórax. Corazón de tamaño normal. Grandes vasos mediastínicos de calibre y trayecto normales. Leve ateromatosis calcificada aorto-coronarias. No se visualizan linfonodos mediastínicos mayores de 10 mm de diámetro. Espondilosis dorsal, no se visualizan lesiones óseas traumáticas ni destructivas.

Impresión:
Cuerpo extraño endobronquial en el bronquio segmentario basal inferior izquierdo que oblitera su lumen y produce atelectasia parcial de este. Importante engrosamiento del bronquio para los segmentos basales del LII. Ateromatosis aorto-coronaria.